Tomografía computada de tórax
Descripción de hallazgos: Se obtiene adecuado contraste de la arteria pulmonar y de sus ramas principales y segmentarias. La arteria pulmonar presenta un calibre previo a su bifurcación de 20 mm. En la rama común de los segmentos basales y en el segmento superior del lóbulo inferior izquierdo se observa un defecto de llene lineal, no oclusivo. Corazón de tamaño habitual. No se observan linfonodos mediastínicos aumentados de tamaño. Aorta de trayecto y calibre habitual. Árbol traqueobronquial principal permeable. Se observan nódulos pulmonares en los segmentos anterior y posterior del lóbulo superior derecho de 8 y 11 mm respectivamente. A izquierda se observan dos nódulos de 6 y 4 mm, ubicados el lóbulo inferior, en sus segmentos anteromedial y lateral respectivamente. Elementos de osteosíntesis en cuerpos vertebrales dorsales bajos. Con respecto a examen previo del 6.2.10 se observa que han aparecido nuevas lesiones escleróticas en algunos cuerpos vertebrales dorsales.
Impresión: Tromboembolismo pulmonar segmentario del lóbulo inferior, no oclusivo. Nódulos pulmonares sugerentes de implantes secundarios. Lesiones escleróticas en algunos cuerpos vertebrales dorsales, de reciente aparición.